Hallazgos: Vía aérea principal permeable. No se identifica imágenes de condensación ni nódulos pulmonares sospechosos. Superficies pleurales y pericardio sin alteraciones. Corazón de tamaño normal. Grandes vasos mediastínicos de calibre normal. No se observa linfonodos mediastínicos aumentados de tamaño. Esqueleto torácico sin lesiones infiltrativas. Disminución del diámetro anteroposterior del tórax, con menor diámetro medido a nivel del tercio distal del cuerpo esternal, con índice de Haller de 3,2. Tilt esternal de 25°, con apertura del ángulo hacia la derecha.
Impresión: Sa